TC de tórax

Hallazgos:
Vía aérea principal permeable. No se observan imágenes de condensación. Pequeños nódulos pulmonares bilaterales de hasta 3 mm, estables en tamaño respecto a examen previo. No se observa derrame pleural ni neumotórax. Grandes vasos mediastínicos de trayecto y calibre normales. Corazón de tamaño normal. Linfonodos mediastínicos e hiliares de tamaño normal.

Impresión diagnóstica:
Pequeños nódulos pulmonares bilaterales estables en tamaño.